TC DE TÓRAX
DESCRIPCIÓN DE HALLAZGOS: Adecuada opacificación de la arteria pulmonar y sus ramas principales, no identificando defectos de llenado sugerentes de trombos. Cámaras cardíacas de tamaño conservado. Tronco de la arteria pulmonar de calibre normal, mide 19 mm. Aorta torácica de calibre y trayecto conservado, sin alteraciones parietales significativas. Pericardio fino, sin derrame. Superficies pleurales sin alteraciones. Árbol traqueobronquial principal permeable. No se aprecian focos de condensación ni nódulos pulmonares mayores de 5 mm. Linfonodos mediastínicos de tamaño conservado. Esqueleto torácico sin lesiones agresivas evidentes.
IMPRESIÓN: Estudio sin signos de tromboembolismo pulmonar.